Tomografía computada de tórax

Hallazgos:
Arbol traqueo-bronquial permeable. Escasas opacidades basales bilaterales subpleurales inespecíficas. Nódulo sólido de lóbulo superior izquierdo sin cambios, mide 3 mm. No se observa derrame pleural ni neumotórax. Corazón de tamaño normal. Grandes vasos mediastínicos de trayecto y calibre conservado. Leve ateromatosis parcialmente calcificada aórtica. No se observa derrame pericárdico. No se observan linfonodos mediastínicos aumentados de tamaño. Pequeñas imágenes óseas escleróticas no específicas sin cambios.

Impresión:
Nódulo pulmonar derecho estable.